Tomografía computada de tórax

Hallazgos:
Árbol tráqueo-bronquial principal permeable. Pequeño foco de relleno alveolar periférico basal posterior derecho. No se observa derrame pleural. Bandas atelectásicas subsegmentarias en LM y ambos lóbulos inferiores, estas últimas en menor cuantía que en examen previo. Leves cambios fibrosos en lóbulos superiores. Pequeñas bronquiolectasias en segmento lingular inferior y basal lateral del LID. Grandes vasos mediastínicos de trayecto y calibre normal. Calcificaciones parietales en aorta y arteria subclavia izquierda. No se observa linfonodos mediastínicos aumentados de tamaño. Algunos están calcificados. Linfonodos hiliares derechos calcificados. Todos sin cambios con respecto a estudio previo. Corazón con leve crecimiento de la aurícula izquierda, ya evidenciado anteriormente. Calcificaciones arterias coronarias. Fractura costal derecha de quinta costilla derecha con signos de consolidación parcial.

Impresión:
Pequeño foco de condensación basal posterior derecho que puede corresponder sólo a atelectasia. Fractura costal derecha parcialmente consolidada. Ateromatosis aortocoronaria y de arteria subclavia izquierda.